Tomografía computada de tórax
Descripción de hallazgos: Árbol traquebronquial principal permeable. Cánula traqueal a 44 mm de la carina. La opacidades pulmonares bilaterales retractiles han disminuido de densidad, persistiendo distorsión de la arquitectura pulmonar con bronquiectasias por tracción de predominio basal. No han aparecido nuevas opacidades pulmonares. Grandes vasos mediastínicos de calibre normal. Corazón de tamaño normal. Pericardio sin alteraciones. No se observan linfonodos mediastínicos ni hiliares mayores 10 mm. Catéter central periférico izquierdo con extremo distal en vena cava superior. Esqueleto torácico sin lesiones de aspecto agresivo.
Impresión: Control de neumonía multifocal con signos de organización, muestra disminución de las opacidades y persistencia de la distorsión de la arquitectura pulmonar.